TC de tórax

Descripción de hallazgos:
Tráquea y bronquios permeables, de calibre conservado. Parénquima pulmonar de estructura normal, sin focos de condensación ni nódulos mayores de 3 mm. Bandas de origen atelectásico o cicatricial en los lóbulos inferiores. No se observa derrame pleural. Grandes vasos de trayecto y calibre conservado. Corazón de tamaño normal. Pericardio sin alteraciones. Linfonodos hiliares y mediastínicos de tamaño normal.

Impresión:
Examen sin hallazgos significativos.